Tomografía computada de tórax

Hallazgos:
Vía aérea principal permeable. No se observa imágenes de condensación. Bandas atelectásicas en lóbulo medio y lóbulos inferiores. Algunos nódulos pulmonares bilaterales periféricos, menores de 4 mm. Nódulo completamente calcificado de 10 mm en el segmento basal lateral del lóbulo inferior izquierdo, benigno. No se observa derrame pleural ni neumotórax. Grandes vasos mediastínicos de calibre normal. Corazón levemente aumentado de tamaño. Linfonodos mediastínicos de tamaño normal. Leve aumento difuso de tamaño de la glándula tiroides.

Impresión diagnóstica:
Bocio difuso. Cardiomegalia leve.